Tomografía computada de tórax
Hallazgos: Examen técnicamente adecuado, con buena opacificación de la arteria pulmonar y sus ramas. No se observan defectos de llene en el árbol arterial pulmonar compatibles con trombos. Tronco de la arteria pulmonar de 29 mm de diámetro. Cámaras cardiacas de tamaño conservado, con relación VD/VI menor a 1. Grandes vasos mediastínicos sin alteraciones. No se observa dilatación de arterias bronquiales. Múltiples nódulos y masas pulmonares sólidas con distribución aleatoria, la de mayor tamaño de 39 mm con relace heterogéneo en el LM. sin cambios respecto a examen previo. Ha aumentado la extensión de los focos de vidrio esmerilado, de distribución parchada y peribroncovascular, visibles actualmente en todos los lóbulos. Quiste pulmonar apical derecho sin cambios. Superficies pleurales y pericardio sin alteraciones. Árbol traqueobronquial principal permeable, con disminución de calibre a nivel distal de ambos bronquios principales y lobares secundario a compresión extrínseca por conglomerados adenopáticos mediastínicos e hiliares bilaterales. El conglomerado adenopático para aórtico presenta leve mayor tamaño, actualmente de 40 mm (previo 36 mm). El resto de los conglomerados presenta similar tamaño con respecto a examen previo. Cambios postquirúrgicos de la región cervical anterior baja, sin cambios. El tejido con desnidad de partes blandas descrito en mediastino anterior presenta menor tamaño que en examen previo, actualmente de 15 x 18 mm (previo 23 x 23 mm). Lesiones hipodensas mal definidas que comprometen el esternón y cuerpos vertebrales dorsales, sin cambios.
Impresión: Examen sin evidencia de tromboembolismo pulmonar agudo ni crónico. Nódulos pulmonares bilaterales compatibles con implantes secundarios de primario conocido, sin cambios. Vidrio esmerilado de leve mayor extensión con respecto a examen previo, que pudieran estar en el contexto de fenómenos hemorrágicos o inflamatorios. Adenopatías mediastínicas e hiliares bilaterales, con disminución del calibre de la vía aérea por compresión extrínseca. Lesiones del esqueleto toráxico de aspecto secundario sin cambios.